TC de tórax
Hallazgos: Árbol traqueo-bronquial principal permeable. Ascenso del hemidiafragma izquierdo. Múltiples focos nodulares subsólidos en ambos campos pulmonares, de distribución aleatoria y predominio periférico. Nódulo sólido de 20 mm en la língula. Focos de condensación periféricos de base pleural y densidad heterogénea en los segmentos posterior del lóbulo superior derecho, superior del lóbulo inferior derecho y basal anteromedial del lóbulo inferior izquierdo Derrame pleural izquierdo, de leve cuantía. Defecto de llene central en ramas de la arteria pulmonar para los segmentos anterior del lóbulo superior derecho y basal anteromedial del lóbulo inferior izquierdo, compatible con trombosis. Otros pequeños defectos en ramas subsegmentarias del lóbulo superior derecho y lóbulos inferiores. Tronco de la arteria pulmonar de 24 mm de diámetro. Cámaras cardiacas de tamaño conservado, con relación VD/VI < 1. Pericardio sin alteraciones. No se observa linfonodos mediastínicos aumentados de tamaño. Esqueleto torácico sin lesiones traumáticas ni infiltrativas evidentes.
Impresión diagnóstica: Múltiples nódulos subsólidos bilaterales y nódulo sólido en la língula, sugerentes de implantación secundaria. Tromboembolismo pulmonar de aspecto reciente segmentario y subsegmentario bilateral, sin signos de sobrecarga ventricular. Focos de condensación periféricos bilaterales, que pueden corresponder a infartos pulmonares. Derrame pleural izquierdo, de leve cuantía.